HALLAZGOS: Vía aérea principal permeable. Pulmones sin imágenes de condensación. Nódulo subpleural de 3 mm en el segmento anterior del LSD. Atelectasia subsegmentaria en el segmento medial del lóbulo medio. Corazón de tamaño normal. Calcificaciones parietales coronarias. Grandes vasos mediastínicos de trayecto conservado. Leve dilatación de la aorta ascendente, mide hasta 41 mm. Placas hipodensas parietales aórticas. No se observa linfonodos mediastínicos aumentados de tamaño. Esqueleto torácico sin lesiones infiltrativas ni traumáticas.
IMPRESIÓN: Examen sin hallazgos de diseminación secundaria en el tórax. Leve dilatación de la aorta ascendente. Ateromatosis aortica y coronaria.